Tomografía computada de tórax

Descripción de hallazgos:
Válvula aórtica bicúspide, sin calcificaciones. Elongación del segmento del arco aórtico entre la arteria carótida primitiva y la arteria subclavia izquierda. No se observa reestenosis en zona de coartación operada. No se observa vasos colaterales dilatados. Medidas de la aorta: Segmento Diámetros (mm) Anillo valvular aórtico 32 Porción sinusal 42 Unión sino-tubular 33 Aorta ascendente 32 Arco aórtico transverso (entre carotida y AS izq) 28 Istmo 23 Aorta descendente proximal 28 Aorta a la altura del tronco celíaco 18 Aorta a la altura de la arteria mesentérica superior 17 Aorta a la altura de las arterias renales 15 Aorta infrarrenal 14 Tronco de la arteria pulmonar de diámetro normal, de 26 mm. Corazón aumentado de tamaño, con leve dilatación e hipertrofia de las paredes del ventrículo izquierdo. Linfonodos mediastínicos de tamaño normal. Superficies pleurales y pericardio sin alteraciones. Árbol traqueo-bronquial principal permeable. Pulmones adecuadamente insuflados, sin imágenes de condensación ni nódulos mayores a 4 mm. Esqueleto torácico sin lesiones traumáticas ni destructivas.

Impresión:
Control de coartación aórtica operada, sin signos de re-estenosis. Válvula aórtica bi cuspide. Leve dilatación de la porción sinusal de la raíz aórtica. Cardiomegalia, con leve dilatación e hipertrofia del ventrículo izquierdo.